Tomografía computada de tórax

Hallazgos:
Vía aérea principal permeable. Persisten opacidades reticulares pulmonares bilaterales periféricas asociadas a vidrio esmerilado, de predominio basal, con algunas bronquiolectasias por tracción, sin panalización y con pequeños focos de relleno alveolar periféricos en los lóbulos superiores, de similar cuantía y distribución. No se observa nódulos pulmonares. Tampoco derrame pleural. Grandes vasos mediastínicos permeables y de calibre conservado. Glándula tiroides con nódulos hipodensos bilaterales. Reservorio subcutáneo pectoral derecho, con extremo de catéter en vena cava superior. Corazón de tamaño normal, no se observa derrame pericárdico. Hernia hiatal por deslizamiento. No se observaron adenopatías. Sin lesiones óseas de carácter agresivo. Fractura con signos de consolidación en evolución del sexto arco costal anterior izquierdo.

Impresión:
Enfermedad pulmonar intersticial fibrótica, estable. Nódulos tiroideos. Hernia hiatal. Fractura costal izquierda.